DESCRIPCIÓN DE HALLAZGOS: Árbol tráqueo-bronquial principal permeable. Leve enfisema paraseptal y centrolobulillar de predominio en lóbulos superiores. Tenue patrón reticular periférico basal y aumento de atenuación en vidrio esmerilado bilateral. Pulmones bien insuflados, sin imágenes de condensación ni nódulos mayores de 2 mm. No se observa derrame pleural. Grandes vasos mediastínicos de trayecto y calibre normal. Placas de ateroma en la pared aórtica y en arterias coronarias. Corazón de tamaño normal. No se observa linfonodos mediastínicos aumentados de tamaño. Linfonodos axilares aumentados de tamaño de hasta 23 mm. Catéter venoso en vena cava superior.
IMPRESIÓN: Linfonodos axilares aumentados de tamaño. Leve enfisema pulmonar. Hallazgos de enfermedad intersticial posiblemente relacionada al tabaco. Aterosclerosis aórtica y coronaria.